Informe de TC de tórax
Antecedentes clínicos de neumonía adquirida en la comunidad. No se cuenta con exámenes previos. Hallazgos. Tráquea y bronquios principales permeables, leve engrosamiento difuso de las paredes bronquiales y leve dilatación cilíndrica bronquial en lóbulos superiores y lóbulo medio. Tapones mucosos bronquiales y bronquiolares bilaterales. Focos de condensación periféricos en lóbulos superiores, se acompañan de nódulos centrolobulillares, algunos con patrón en árbol en brote. Hallazgos similares en menor cuantía en los lóbulos inferiores. Leve mosaico de perfusión asociado. Cisura accesoria en el lóbulo superior izquierdo. Atelectasia segmentaria en língula. No se observa derrame pleural. Engrosamiento pleuropulmonar en lóbulos superiores y, en menor medida, en segmentos superiores de los lóbulos inferiores. Corazón de tamaño normal. Arteria pulmonar de calibre conservado. Aorta de calibre y trayecto normales. No se observa linfonodos mayores de 10 mm, algunos están calcificados. No se observa lesiones óseas. Pequeños nódulos tiroideos hipodensos.
Impresión: Focos de condensación y signos de bronquiolitis infecciosa bilateral. Bronquiectasias bilaterales. Engrosamientos pleuropulmonares superiores bilaterales, hallazgo que puede ser inespecífico o ser manifestación de fibroelastosis pleuropulmonar. Atelectasia crónica parcial lingular.